TC de tórax
Hallazgos: Árbol traqueobronquial principal permeable. No se observan focos de condensación ni nódulos sospechosos. Atelectasias subsegmentarias bibasales y de segmento anterior del LSD. Imagenes aisladas de enfisema centrilobulillar. Superficies pleurales y pericardio sin alteraciones. Leve crecimiento bi auricular cardiaco. Grandes vasos mediastínicos de trayecto y calibre normal. Placas calcificadas en tronco braquiocefálico, arteria subclavia izquierda, de arco y aorta descendente, No se observan linfonodos mayores a 10 mm. Esqueleto torácico sin lesiones de aspecto agresivo. Estómago poco distendido con ascenso cuerpo y fondo gástrico con adecuada posición de la unión esofagogástrica y rotación órgano axial del estómago. No se observan signos de complicación Tiroides con nódulo a izquierda.
Impresión: Mínimo enfisema centrolobulillar. Hernia hiatal con ascenso gástrico y rotación órgano axial gástrica, sin signos de complicación. Nódulo tiroideo, complementar con ultrasonido. Moderada ateromatosis calcificada de aorta y algunos vasos supra aórticos.